TC de tórax

Hallazgos:
Árbol traqueobronquial principal permeable. No se observa imagen de condensación. Nódulo sólido de 4 mm en el segmento anteromedial del lóbulo inferior izquierdo (imagen 188). Atelectasias subsegmentarias cicatricial de los segmentos anterior del lóbulo superior derecho con leve dilatación bronquial. Adherencia pleural diafragmática en el lóbulo medio. Leve enfisema paraseptal y centrolobulillar en las regiones superiores. Superficies pleurales y pericárdica sin alteraciones. Corazón de tamaño normal. Grandes vasos mediastínicos de calibre trayecto normales. Placas ateromatosas calcificadas aisladas en aorta descendente. Calcificación en el tronco de la coronaria izquierda. No se observan linfonodos mediastínicos ni hiliares aumentadas tamaño. No observo lesiones óseas traumáticas ni destructivas. Espondilosis dorsal.

Impresión:
Leve enfisema pulmonar Cicatriz parenquimatosa en el lóbulo superior derecho.